Informe de TC de tórax

Hallazgos:
Árbol traqueo-bronquial principal permeable. Ha aumentado significativamente el compromiso pulmonar multifocal, comprometiendo todos los segmentos pulmonares, de predominio en la periferia y segmentos posteriores, que actualmente presenta áreas de condensación y de opacidades en vidrio esmerilado; la extensión estimada del compromiso en forma visual impresionan de aproximadamente un 50% del parénquima pulmonar. No se identifica derrame pleural ni neumotórax. Corazón de tamaño normal, sin derrame pericárdico. Calcificación del plano valvular aórtico y de las coronarias. Grandes vasos mediastínicos de trayecto y calibre normales. Ateromatosis aórtica y de vasos supraaórticos. Catéter venoso izquierdo de inserción periférica con extremo distal en vena braquiocefálica izquierda. No se observan linfonodos mediastínicos ni axilares aumentados de tamaño. Esqueleto torácico sin lesiones infiltrativas ni traumáticas.

Impresión diagnóstica:
Aumento significativo del compromiso pulmonar multifocal. Ateromatosis aórtica, supraaórtica y coronaria.